TOMOGRAFÍA COMPUTADA DE TÓRAX
HALLAZGOS: Estudio artefactuado por endurecimiento del haz de extremidad superior izquierda. No se observan defectos de llene endoluminales en árbol arterial pulmonar compatibles con trombos. Cardiomegalia a expensas de las aurículas, cámaras cardiacas con relación VD/VI < 1. Tronco de arteria pulmonar dilatada, mide 38 mm de diámetro. Calcificaciones parietales en ambas arterias coronaria, aorta, subclavias, tronco arterial braquiocefálico y ramas viscerales de aorta abdominal. Derrame pericárdico de gran cuantía. No se observa linfonodos mediastínicos aumentados de tamaño. Adenopatía retrocrural izquierda de 10 mm. Arbol traqueobronquial con tubo endotraqueal a 21 mm de la carina. No se observan focos de condensación ni nódulos sospechosos. Atelectasia de lóbulo inferior y de segmento posterior de lóbulo superior derecho. Atelectasia basal izquierda. Derrame pleural derecho de moderada cuantía y a izquierda leve - moderado. Cambios degenerativos en columna torácica. No se observa lesiones óseas infiltrativas. Marcapasos en espesor de tejido subcutáneo de región pectoral derecha con extremo distal de electrodo en ventrículo derecho, adyacente al septo interventricular Sonda enteral con extremo distal en fondo gástrico.
IMPRESIÓN: Examen sin hallazgos sugerentes de tromboembolismo pulmonar Cardiomegalia asociado a moderado derrame pericárdico. Arteria pulmonar dilatada. Atelectasias de lóbulos inferiores secundarias a derrame pleural de moderada cuantía mayor a derecha. Ateromatosis aortocoronaria, de vasos supraaórticos y de ramas viscerales aórticas. Adenopatía retrocrural izquierda inespecífica.